Informe de TC de tórax

Antecedentes clínicos:
Insuficiencia respiratoria. Obs NAC x Covid 19, considerar TEP. No se cuenta con estudios previos.

Hallazgos:
Adecuada opacificación de la arteria pulmonar y sus ramas principales, no identificando defectos de llene en el árbol arterial sugerentes de tromboembolismo pulmonar. Corazón de tamaño normal, con relación VD / VI menor de 1. Tronco de la arteria pulmonar de 27 mm. Aorta torácica de calibre normal, con leve ateromatosis mixta en el arco y aorta descendente. Troncos supraaórticos de origen habitual y permeables, con algunas calcificaciones en origen de subclavia izquierda. Pericardio fino, sin derrame. No se observa derrame pleural. Vía aérea central principal permeable. Opacidades en vidrio esmerilado bilateral asociados a engrosamiento de los septos de predominio periférico en lóbulos superiores. En lóbulo medio y língula se identifican además algunos focos de vidrio esmerilado de morfología nodular, tanto periféricos como peribronquiales. En lóbulos inferiores el compromiso está determinado principalmente por bandas parenquimatosas e imágenes de condensación que muestran cierto predominio peribronquial asociado a diminución del volumen pulmonar con distorsión y dilatación bronquial. Estos últimos hallazgos mencionados han sido descritos en controles seriados de algunos casos como elementos de organización. Quistes subplrurales bilaterales y bronquiectasias también son visibles en lóbulos superiores. Adenopatías paratraqueales inferiores bilaterales, subcarinales e hiliares bilaterales, las de mayor tamaño en hilio derecho de hasta 22mm y subcarinales de 18 mm. Esqueleto sin lesiones agresivas evidentes. Lesión esclerótica en cuerpo vertebral lumbar alto, con el aspecto de un foco de enostosis. Elementos de osteosíntesis en vértebras lumbares.

Impresión:
Estudio sin evidencia de tromboembolismo pulmonar. Hallazgos altamente sugerentes de neumonía covid 19. Adenopatías mediastínicas e hiliares bilaterales, posiblemente reactivas. Leve ateromatosis aórtica y de vasos supraaórticos.